INFORME DE TC DE TÓRAX
HALLAZGOS: Secreciones en el lumen traqueal. En ambos pulmones se observan opacidades en vidrio esmerilado asociado a retículo intralobulillar, que le dan aspecto de empedrado, lo que es más destacado en el pulmón derecho. En los lóbulos inferiores se observan condensación de predominio central y morfología lineal. Condensación subpleural basal posterior izquierda. Derrame pleural bilateral mayor a derecha. Discreto neumotórax izquierdo. Leve enfisema mediastínico. Corazón aumentado de tamaño a expensas principalmente de las aurículas. Recambio valvular mitral y tricuspideo. No se observa derrame pericárdico. No se observan colecciones en el mediastino. Adenopatía paratraqueal derecha de 1.5 cm de diámetro. Hay otros linfonodos también aumentados de tamaño aunque de menor diámetro. Regiones visibles del bazo y el parénquima hepático, de aspecto normal, sin lesiones focales. Sonda enteral insinuada en el estómago.
IMPRESIÓN: Recambio valvular mitral y tricuspideo. Cambios post quirúrgicos. Derrame pleural bilateral mayor a derecha. Las opacidades visualizadas en el parénquima pulmonar son inespecíficas, pudieran ser secundarias a una enfermedad infecciosa Corazón aumentado de tamaño a expensas de las aurículas. Adenopatías medasitínicas.